TOMOGRAFÍA COMPUTADA DE TÓRAX

DESCRIPCIÓN DE HALLAZGOS:
Vía aérea principal permeable. Bronquiectasias cilíndricas en todos los segmentos pulmonares, principalmente en los lóbulos inferiores. No se observa focos de condensación. Bandas parenquimatosas y pequeñas calcificaciones en el segmento superior del lóbulo inferior derecho, de aspecto secuelar. Opacidades en vidrio esmerilado en los segmentos lateral del lóbulo medio y superior del lóbulo inferior derecho. No se observa nódulos sospechosos. No se identifica derrame pleural. Grandes vasos mediastínicos de calibre normal. Corazón de tamaño normal, no se observa derrame pericárdico. Linfonodos mediastínicos de tamaño normal, algunos linfonodos hiliares calcificados. Pequeña hernia hiatal por deslizamiento. No se observa lesiones óseas destructivas. Lesión nodular exofítica hipodensa en el riñón izquierdo, de 46 mm, de aspecto quístico.

IMPRESIÓN:
Bronquiectasias bilaterales. Vidrio esmerilado en lóbulo medio y lóbulo inferior derecho, que puede ser de origen inflamatorio. Pequeña hernia hiatal.